TC de tórax

Hallazgos:
Árbol tráqueo-bronquial principal permeable. No se observa neumomediastino. Tubo endotraqueal con su extremo distal a 31 mm de la carina. Sonda enteral con su extremo distal en el antro. Múltiples focos de condensación, en ambos ápices pulmonares asociados a áreas de vidrio esmerilado rodeándolos y en el aspecto posterior de ambos lóbulos inferiores, con broncograma aéreo. Tubo de drenaje ingresando por el tercio medio del pulmón izquierdo, con su extremo distal en ápice pulmonar. Cámaras cardíacas de tamaño normal. Aorta de trayecto y calibre habitual, sin imágenes sugerentes de lesión traumática.

Impresión diagnóstica:
Múltiples focos de condensación pulmonar, cuyo diagnostico diferencial incluye neumonia versus contusion pulmonar. No se observa zonas de laceración pulmonar,